Informe de TC de tórax

Hallazgos:
Árbol traqueo-bronquial principal permeable. Enfermedad pulmonar difusa fibrosante con aumento de tamaño y extensión de las bronquiectasias y bronquiolectasias por tracción manteniendo su predominio en lóbulos superiores, LM y língula, asociando actualmente panalización inicial en língula y segmento apical del LSD. Destaca mayor engrosamiento de las paredes bronquiales con focos de condensación peribroncovasculares en comparación con estudio previo. También han aumentado en número y tamaño los quistes pulmonares bilaterales. No se observa nódulos pulmonares sospechosos, Superficies pleurales y pericardio sin alteraciones. Corazón de tamaño normal. Grandes vasos mediastínicos de trayecto y calibre normales. Ateromatosis calcificada aortica. Aumento de tamaño y número de las adenopatías mediastínicas. Como ejemplo, una paratraqueal derecha que media 11 mm, actualmente mide 13 mm. Esqueleto torácico sin lesiones traumáticas ni infiltrativas evidentes. Espondilosis dorsal. Tiroides de bordes nodulares, sin cambios. Hernia hiatal por deslizamiento sin signos de complicación.

Impresión diagnóstica:
Enfermedad pulmonar fibrosa broncocéntrica, con signos de progresión al comparar con estudio previo.